TOMOGRAFÍA COMPUTADA DE TÓRAX
HALLAZGOS: Árbol tráqueo-bronquial principal permeable. Grandes vasos mediastínicos de trayecto y calibre normal. Aterosclerosis aórtica y coronaria. Pulmones poco insuflados, sin imágenes de condensación. En el segmento lingular se observa dos nódulos calcificados de 4 mm y 3 mm. No se observa derrame pleural. No se observa linfonodos mediastínicos aumentados de tamaño. Corazón de tamaño normal.
IMPRESIÓN: Examen sin evidencia de diseminación intratoracica de su patología de base. Nódulos calcificados en segmento lingular, benignos.